Descripción de hallazgos:
Examen técnicamente adecuado, con buena opacificación de la arteria pulmonar y sus ramas principales. No se observan defectos de llene sugerentes de trombos. Tronco de la arteria pulmonar de calibre normal, mide 25 mm a nivel de bifurcación. Cámaras cardiacas de tamaño normal, sin desviación de septo y con relación VD/VI menor a 1. Grandes vasos mediastínicos de trayecto y calibre normales. Ateromatosis aórtica de vasos supraaórticos. Superficies pleurales y pericardio sin alteraciones. No se observa derrame pleural. Árbol tráqueo-bronquial principal permeable. Foco de condensación y opacidades en vidrio esmerilado bilaterales y periféricas, de predominio posterior. Leve enfisema paraseptal. No se observa linfonodos mediastínicos aumentados de tamaño. Esqueleto torácico sin lesiones de carácter agresivo. Pequeña hernia hiatal por deslizamiento.

Impresión:
Examen negativo para tromboembolismo pulmonar. Hallazgos que podrían corresponder a neumonía por COVID-19. Leve enfisema pulmonar. Ateromatosis aórtica y vasos supraaórticos. Pequeña hernia hiatal.